Informe de TC de tórax

Hallazgos:
Examen técnicamente adecuado, con buena opacificación de la arteria pulmonar y sus ramas. No se observan defectos de llene en el árbol arterial pulmonar compatibles con trombos. Tronco de la arteria pulmonar de 28 mm de diámetro. Cámaras cardiacas de tamaño conservado, con relación VD/VI < 1. Grandes vasos mediastínicos con disposición normal.. No se observan linfonodos mediastínicos aumentados de tamaño. Superficies pleurales y pericardio sin alteraciones. Árbol traqueo-bronquial principal permeable. Foco de condensación-atelectasia que compromete los segmentos basales del LII. A nivel infradiafragmático, se observa aumento de la densidad en la fosa renal izquierda, con contenido hipodenso en el espacio pararrenal posterior, hallazgos inespecíficos.

Impresión:
Examen sin evidencias de tromboembolismo pulmonar. Foco de condensación- atelectasia de los segmentos basales del LII.